Hallazgos: Árbol traqueo-bronquial principal permeable. Atelectásia residual en el lóbulo superior izquierdo, sin cambios de morfología ni tamaño respecto a estudio previo. Los pequeños nódulos del pulmón derecho no presentan cambios (imagen 92,122, 137). No han aparecido otros nódulos. No se observan focos de condensación. Superficies pleurales sin alteraciones. Corazón de tamaño normal. Grandes vasos mediastínicos de calibre conservado. Como variante anatómica se observa una arteria subclavia derecha aberrante con trayecto retroesofágico. No se observan adenopatías hiliares o mediastínicas. No se observan lesiones traumáticas ni infiltrativas del esqueleto torácico. Reservorio de quimioterapia en el espacio subcutáneo pectoral izquierdo, con en el extremo distal del catéter en vena cava superior.
Impresión: Atelectasia cicatricial del LSI sin cambios. Estabilidad en tamaño y densidad de los nódulos pulmonares en control.